Tomografía computada de tórax
Antecedentes clínicos: Absceso periamigdaliano. Obs compromiso mediastínico.
Hallazgos: Extenso enfisema en el mediastino que se extiende desde la región superior, compromete todos los compartimentos, incluyendo posterior. Aumento difuso densidad del tejido adiposo del mediastino y leve cantidad de líquido en la región basal adyacente al pericardio. No se observan colecciones definidas. Este compromiso se extiende hacia la región basal posterior del hemitórax derecho, donde se observa moderada cantidad líquido y gas de que delimita "lóculos". Esta colecciones impresionan ser de ubicación extrapleural. Adyacente se observa derrame pleural y un neumotórax leve que forma un nivel hidroaéreo en la base. A izquierda se visualiza escaso derrame pleural. Tráquea y bronquios permeables. Atelectasia pasiva del lóbulo inferior derecho. No se observan focos de condensación ni nódulos sospechosos. Aorta torácica y arteria pulmonar de calibre conservado. Placas de calcio la pared aórtica y arterias coronarias. Corazón de tamaño normal. Leve derrame pericárdico. Adenopatías mediastínicas de hasta 10 mm. No se identifican lesiones óseas.
Impresión: Extenso neumomediastino y cambios inflamatorios compatibles con mediastinitis. Colección basal posterior en el hemitórax derecho que impresiona extrapleural. Leve hidroneumotórax derecho.